TC DE TÓRAX

HALLAZGOS:
Árbol tráqueo-bronquial principal permeable con engrosamiento en pared anterior de la tráquea a nivel de tiroides, de bordes lisos, que mide 5 mm x 4 mm, posiblemente tejido cicatricial en zona de traqueostomía. Grandes vasos mediastínicos de trayecto y calibre normal. Pulmones bien insuflados, sin imágenes de condensación. Nódulo pulmonar paracisural calcificado de 2 mm en el segmento lateral del LM (imagen 72), de aspecto benigno. No se observa derrame pleural. No se observan linfonodos mediastínicos aumentados de tamaño. Corazón de tamaño normal. Catéter doble J en riñón izquierdo. Válvula de derivación ventricular.

IMPRESIÓN:
Engrosamiento focal de la pared anterior de la tráquea proximal, posiblemente tejido cicatricial.